Informe de TC de tórax
Descripción de hallazgos: El compromiso intersticial de predominio cortical visible en control previo ha experimentado discreto aumento en algunas zonas particularmente en el lóbulo superior derecho y se caracteriza por tenues densidades centro lobulillares. El nódulo del lóbulo superior derecho de aproximadamente 6 mm de diámetro no ha variado. Las evidencias de fibrosis pulmonar no han variado y se caracteriza fundamentalmente por la presencia de bronquiolectasias por tracción en relación a retículo intralobulillar. No se observa panal. No se observa mosaisismo. Los linfonodos mediastínicos no han variado significativamente de tamaño. Silueta cardíaca sin cambios. No se observa derrame pericárdico.
Impresión: Enfermedad pulmonar difusa, con elementos de fibrosis, sin atributos de especificidad. Se observa discreto aumento del compromiso pulmonar en comparación con tomografía computada previa.